Tomografía computada de tórax

Hallazgos:
Traquea y bronquios principales permeables. Nódulo pulmonar de 7 mm en segmento anterior del LSD (adyacente a cisura menor). Disminución de la densidad del parenquima, del calibre de la arteria pulmonar lobar y presencia de bronquiectasia cilíndrica con impactación mucosa que comprometen el lóbulo inferior izquierdo, ademas con leve hipertrofia de arteria bronquial. Calcificaciones parietales y en los velos de la aorta, dilatación del segmento ascendente a 4 cm. No se observan linfonodos mediastínicos, hiliares ni parietales aumentados de tamaño. Corazón de tamaño normal. No se observa derrame pleural ni pericardico. Estructura ósea sin hallazgos significativos

Impresión:
Nódulo pulmonar de naturaleza indeterminada. Atenuación en mosaico por probable patología de vía aérea. Ateromatosis aortica.